ANTECEDENTES CLÍNICOS: enfisema pulmonar centro-lobulillar. Discreta disminución de volumen del lóbulo superior izquierdo a expensas de su segmento ápico posterior fundamentalmente. Foco de condensación y extensa área de atenuación en vidrio esmerilado en el segmento lingular. Banda atelectásica en el lóbulo inferior izquierdo. Ascenso de la cúpula frénica izquierda. Tenue área de atenuación en vidrio esmerilado en el lóbulo superior derecho. Árbol tráqueo-bronquial principal permeable. Cámaras cardíacas de tamaño normal. Estructuras vasculares mediastínicas de trayecto y calibre normales. Linfonodos mediastínicos paratraqueales bilaterales, no mayores de 10 mm en el eje corto. No se observa derrame pleural.
Impresión: Enfisema pulmonar. Foco de condensación lingular compatible con neumonia.